Informe de TC de tórax

Hallazgos:
Árbol traqueo-bronquial principal permeable. Engrosamiento de paredes bronquiales. Bronquiectasias cilíndricas difusas y otras quísticas en el segmento apical LSD, ya descritas en tomografía previa. Pulmones sin imágenes de condensación. Tenues opacidades nodulares aisladas en vidrio esmerilado periféricas en el segmento superior del LII. Engrosamiento septal liso en lóbulos inferiores, de predominio derecho. Nódulo sólido de 3 mm en el segmento apical del LSD (imagen 51). Se identifica algunos escasos pequeños nódulos pulmonares calcificados, benignos. Mínimo enfisema paraseptal. Superficies pleurales y pericárdica sin alteraciones. Corazón levemente aumentado de tamaño a expensas de la aurícula izquierda. Grandes vasos mediastínicos de trayecto y calibre normales. Algunas placas calcificadas en el arco aórtico, coronaria izquierda y subclavia derecha. No se observa linfonodos mediastínicos aumentados de tamaño. Esqueleto torácico sin lesiones infiltrativas evidentes. Leve acuñamiento anterior, espondilosis y cambios degenerativos discales en segmentos vertebrales dorsales medios. Vesícula con cálculos calcificados.

Impresión diagnóstica:
Bronquiectasias bilaterales, predominantes en el lóbulo superior derecho. Tenues opacidades en vidrio esmerilado en el LII, que pueden tener un origen inflamatorio. Leves signos de edema pulmonar. Mínimo enfisema paraseptal. Pequeño nódulo pulmonar en el LSD, inespecífico. Cardiomegalia. Ateromatosis aortocoronaria. Colelitiasis.